Descripción de hallazgos:
Árbol tráqueo-bronquial principal permeable. Disminución del volumen pulmonar izquierdo, con imágenes lineales retráctiles en el lóbulo superior y alteraciones de la pared torácica a este nivel, compatibles con secuelas actínicas, sin cambios respecto a examen previo. No se observa nódulos pulmonares sospechosos. Grandes vasos mediastínicos de trayecto y calibre normal. Superficies pleurales y pericardio sin alteraciones. Corazón de tamaño normal. No se observa linfonodos mediastínicos aumentados de tamaño. Linfonodos paraaórticos y retrocrurales de hasta 6 mm, sin cambios respecto a estudio previo.

Impresión diagnóstica:
Examen sin variación respecto a estudio previo.